Tomografía computada de tórax
Hallazgos: Vía aérea principal permeable. No se observa focos de condensación. Nódulo calcificado de 3 mm en el segmento posterior del lóbulo superior derecho (imagen 106), sin cambios. No han aparecido nuevos nódulos. Grandes vasos mediastínicos permeables y de calibre normal. Corazón de tamaño conservado. Superficies pleurales y pericardio sin alteraciones. No se observa derrame. No se identifican adenopatías mediastínicas. Reservorio de quimioterapia en región pectoral derecha, con extremo distal del catéter en vena cava superior. No se observa lesiones óseas infiltrativas en el esqueleto torácico.
Impresión: Pequeño nódulo calcificado en lóbulo superior derecho, sin cambios.